Tomografía computada de tórax

Hallazgos:
Examen realizado con aporte de medio de contraste por vía oral, que demuestra un esófago torácico moderadamente dilatado, con nivel hidroaéreo, cambios postquirúrgicos de funduplicatura, con una imagen de perforación de 5 mm en el aspecto lateral izquierdo del esófago torácico distal, y colección poco delimitada con amplio paso de medio de contraste periesofágica, la cual mide aproximadamente 7 cm contiene líquido y gas, en el cual se extiende en forma de burbujas hacia el mediastino y tejidos blandos del cuello. Ateroma parcialmente calcificado de la aorta torácica. Corazón aumentado de tamaño, crecimiento de aurícula izquierda. Moderado derrame pleural bilateral, con atelectasia pasiva parcial de segmentos basales de lóbulos inferiores. Tráquea y bronquios principales permeablesno pulmones presentan alteración de la arquitectura, con presencia de nódulos peri linfáticos en ambos lóbulos superiores, alguno con calcificación parcial, retractiles.

Impresión diagnóstica:
Signos de perforación del esófago torácico distal. Colección peri esofágica distal hidroaérea, neumomediastino secundario. Derrame pleural bilateral. Alteración pulmonar difusa micronodular, que impresionan como secuela de enfermedad granulomatosa, probablemente silicosis.